Tomografía computada de tórax
Descripción de hallazgos: Árbol tráqueo-bronquial principal permeable. Grandes vasos mediastínicos de trayecto y calibre normal. Pulmones bien insuflados, sin imágenes de condensación. Bandas atelectásicas subsegmentaria bisasales. Nódulos indeterminados de aproximadamente 4 mm en segmento lateral del lóbulo medio y segmento posterior del lóbulo superior derecho. Nódulos calcificados en língula. No se observa derrame pleural. No se observa linfonodos mediastínicos aumentados de tamaño. Corazón de tamaño normal. Dos nódulos tiroideos izquierdos.
Impresión diagnóstica: Nódulos pulmonares indeterminados derechos. Nódulos tiroideos que se sugiere caracterizar por ecografía.